TC de tórax

Hallazgos:
No se observa defectos de llene del árbol arterial pulmonar compatibles con trombos de tipo agudo ni crónico. Flujo enlentecido en la arteria pulmonar derecha, similar a examen previo. Las venas pulmonares derechas también son pequeñas. Tronco de la arteria pulmonar de 34 mm de diámetro. Corazón de tamaño aumentado a expensas del las cámaras derechas, con relación VD/VI > 1. Grosor de la pared libre del VD de 5 mm, con convexidad del septo interventricular hacia la izquierda, además de dilatación y reflujo de contraste hacia vena cava inferior y venas hepáticas. Leve derrame pericárdico. Adenopatías hiliares izquierdas, paratraqueales derechas, subcarinales y paraaorticas de hasta 14 mm, de leve mayor tamaño. Leve derrame pleural bilateral, no presente en examen previo. Pulmón derecho disminuido de volumen. Árbol tráqueo-bronquial principal permeable. Traqueomegalia y traqueoceles sin cambios. Engrosamiento parietal de tráquea, bronquios principales y segmentarios, con algunos tapones mucosos, asociados a extensas bronquiectasias quísticas, varicosas y cilíndricas de predominio a derecha, algunas con contenido de baja densidad formando niveles hidroaéreos, también sin variaciones. Patrón en mosaico con diminución del calibre de los vasos segmentarios en las áreas hipodensas, nódulos centrolobulillares y árbol en brote comprometiendo todos los segmentos del LSI y los segmentos superior, basal lateral y anteromedial del LII, de similar extensión a examen previo. No se observa focos de condensación ni nódulos sospechosos. Esqueleto torácico sin lesiones traumáticas ni infiltrativas evidentes. Catéter venoso yugular derecho con extremo distal en vena cava superior. Leve cantidad de líquido libre peritoneal perihepático y periesplénico.

Impresión:
Examen sin hallazgos sugerentes tromboembolismo pulmonar agudo ni crónico. Derrame pleural bilateral leve y mínima ascitis, no evidentes en examen previo. Leve aumento de tamaño de las adenopatías hiliares y mediastínicas. Resto sin cambios significativos.